Tomografía computada de tórax

Descripción de hallazgos:
Arbol traqueo bronquial permeable. Bronquiectasias bilaterales de distribución preferentemente central, con numerosas imágenes de impactación mucosa de bronquios segmentarios y subsegmentarios. Se asocia a un foco de condensación en el segmento apical del lóbulo superior derecho, segmento anterior del lóbulo superior izquierdo, y varios focos lobulillares nodulares. No se observan imágenes sugerentes de enfermedad pulmonar intersticial. Grandes vasos mediastínicos de trayecto y calibre normal. Linfonodos mediastínicos subcarinales derechos calcificados. No se observa derrame pleural. Corazón de tamaño normal. Aorta toráxica con calcificaciones parietales.

Impresión:
Sin evidencias de enfermedad pulmonar difusa. Enfermedad de la vía aérea caracterizada por bronquiectasias, impactación mucosa y signos de bronquiolitis infecciosa. Foco de condensación en ambos lóbulos superiores compatibles con focos neumónicos.